DESCRIPCIÓN DE HALLAZGOS:
Árbol tráqueo-bronquial principal permeable. Pulmones sin imágenes de condensación. Nódulos pulmonares bilaterales (más de 10) de distribución al azar, de hasta 6 mm Opacidad nodular de base pleural de 10 mm en el segmento basal lateral del LID. Banda atelectásica en segmento anteromedial basal del LLI. Grandes vasos mediastínicos de trayecto y calibre normal. Linfonodos supraclaviculares izquierdos de hasta 12 mm y retrocrurales derechos de 7 mm. Leve derrame pleural bilateral, de mayor cuantía a derecha, asociadas a atelectasias subsegmentarias bibasales. Corazón de tamaño normal. Esqueleto óseo sin lesiones de aspecto agresivo.

IMPRESIÓN:
Nódulos y opacidades nodulares pulmonares bilaterales sugerentes de implantes secundarios. Leve derrame pleural bilateral. Adenopatías supraclavicular izquierda y retrocrurales derechas.